Informe de TC de tórax

Hallazgos:
Tráquea y bronquios principales permeables. Parénquima pulmonar bien insuflados, sin imágenes de condensación. Atelectasia subsegmentaria del lóbulo medio. No observo derrame pleural ni pericárdico. Corazón levemente aumentado de tamaño. Calcificación leve de la aorta torácica, y arterias coronarias. No observo alteración de la pleura, ni pericardio. No hay adenopatías mediastínicas. En el esqueleto torácico no se demostró lesiones destructivas, hay cambios degenerativos esperables en la columna dorsal.

Impresión diagnóstica:
Sin evidencia de diseminación torácica. Leve calcificación aórtica.